TC DE TÓRAX
HALLAZGOS: Árbol traqueo-bronquial principal permeable. No se observan focos de condensación ni nódulos de carácter sospechoso. Algunos nódulos centrolobulillares con áreas en vidrio esmerilado predominantemente en lóbulo superior derecho, língula y ambos lóbulos inferiores. Atelectasias subsegmentarias bibasales, lóbulo medio y língula. Superficies pleurales y pericardio sin alteraciones. Corazón de tamaño normal. Grandes vasos mediastínicos de calibre y trayecto conservados. No se observa linfonodos mediastínicos aumentado de tamaño. Esqueleto torácico sin lesiones traumáticas ni infiltrativas evidentes. Ascitis.
IMPRESIÓN: Nódulos centrolobulillares y opacidades en vidrio esmerilado, compatible con signos de bronquiolitis.